Tomografía computada de tórax

Descripción de hallazgos:
Vía aérea principal permeable. Leve dilatación bronquial cilíndrica bibasal. No se observa imágenes de condensación. Nódulos calcificados en segmento anterior del lóbulo superior derecho y en el segmento basal lateral del lóbulo inferior izquierdo, benignos. No se observan nódulos sospechosos. Cambios fibróticos mediales basales e inferiores derechos, en relación a osteofitos prominentes. Superficies pleurales y pericardio sin alteraciones. Tronco de arteria pulmonar de tamaño conservado. Aorta ascendente levemente dilatada, mide de 41 mm de diámetro. Corazón de tamaño conservado. Ateromatosis coronaria. Adenopatía paracardíaca derecha de 10 mm. No se observa lesiones óseas destructivas en el esqueleto torácico. Signos de daño hepático crónico, con esplenomegalia y ascitis leve.

Impresión diagnóstica:
Adenopatía paracardíaca derecha. Leve dilatación de la aorta ascendente. Ateromatosis coronaria. Algunas bronquiectasias bibasales. Signos de daño hepático crónico con hipertensión portal.